Tomografía computada de tórax
Descripción de hallazgos: Árbol tráqueo bronquial principal permeable. Pulmones adecuadamente insuflados. No se observa foco de condensación ni nódulos. Mínimo enfisema centrolobulillar y paraseptal en pulmón derecho. Superficies pleurales y pericardio sin alteraciones. Corazón de tamaño normal. Grandes vasos mediastínicos de trayecto y calibre normales. Placas de ateroma en la pared aórtica y en arterias coronarias. No observo linfonodos aumentados de tamaño. Lesión nodular de la pared del esófago del tercio medio, de contornos imprecisos, de 35 mm de diámetro y con calcificaciones gruesas en su espesor, las que se distribuyen en la región central. El lumen del esófago se observa permeable, sin evidencias de dilatación proximal ni distal. No hay adenopatías adyacentes. Esqueleto torácico sin lesiones infiltrativas evidentes.
Impresión: Sin evidencia de compromiso secundario en este estudio. Lesión parietal nodular esofágica con calcificaciones que puede corresponder a un leiomioma. Ateromatosis aortocoronaria.